TC de tórax
Hallazgos: En el territorio vascular pulmonar no se observan defectos de llene que sugieran tromboembolismo. El tronco de la arteria pulmonar mide 2,5 cm. La relación ventrículo derecho-ventrículo izquierdo es menor de uno. Bandas atelectásicas en ambas regiones basales. Leve derrame pleural izquierdo. Ascenso del hemidiafragma derecho. No se observan focos de condensación. No se observan nódulos pulmonares.
Impresión diagnóstica: Examen negativo para TEP. Atelectasias basales bilaterales. Leve derrame pleural izquierdo.